Tomografía computada de tórax

Hallazgos:
Árbol traqueo-bronquial principal permeable. Se ha retirado el tubo traqueal. Algunas secreciones en el lumen traqueal. Significativa disminución de la condensación y atelectasia de los lóbulos inferiores, persistiendo atelectasias segmentarias basales. Resolución completa de las atelectasias de los lóbulos superiores. Atelectasia parcial de la língula. Superficies pleurales y pericardio sin alteraciones. Corazón de tamaño normal. Grandes vasos mediastínicos de trayecto y calibre normales. Imagen hipodensa periférica en la confluencia venosa yugulo-subclavia izquierda, que pudiera corresponder a pequeño trombo o a artefacto por flujo. No se observan linfonodos mediastínicos aumentados de tamaño. Colección líquida de pared definida, con algunas burbujas de gas en el aspecto anterior de los segmentos visibles espacio visceral y planos musculares superficiales del cuello, que se extiende al mediastino superior. Esqueleto torácico sin lesiones. Sonda enteral con su extremo en estomago. En la glándula suprarrenal izquierda se identifica una lesión nodular de 12 mm, sin cambios.

Impresión:
Disminución de las condensaciones - atelectasias de los lóbulos inferiores y resolución completa del compromiso pulmonar de los lóbulos superiores. Colección líquida cervical anterior según lo descrito.